TC de tórax

Hallazgos:
Árbol traqueo-bronquial principal permeable. Pulmones adecuadamente insuflados, sin imágenes de condensación. Nódulo sólido redondeado de 25 mm en el segmento basal medial del lóbulo inferior derecho. Otros dos nódulos sólidos con halo en vidrio esmerilado en el mismo segmento, paracardiacos. Superficies pleurales y pericardio sin alteraciones. No se observa neumotórax. Corazón de tamaño normal. Grandes vasos mediastínicos de trayecto y calibre normales. No se identifica neumomediastino. No se observan linfonodos mediastínicos aumentados de tamaño. El segundo arco costal anterior derecho presenta una fractura en consolidación parcial.

Impresión:
Nódulos pulmonares derechos, posiblemente evolución de contusiones pulmonares, se sugiere comparar con estudios previos, y eventualmente controlar. Fractura costal alta derecha.